Descripción de hallazgos: Árbol traqueo-bronquial principal permeable. No se identifica focos de condensación ni derrame pleural. Estabilidad en número y tamaño de los pequeños nódulos pulmonares bilaterales. No han aparecido otros nódulos. Superficies pleurales y pericardio sin alteraciones. Corazón de tamaño normal. Grandes vasos mediastínicos de calibre y trayecto normales. No se observa linfonodos mediastínicos o hiliares pulmonares aumentados de tamaño. Esqueleto torácico sin lesiones destructivas ni infiltrativas evidentes.
Impresión: Pequeños nódulos pulmonares bilaterales estables.